HALLAZGOS: No se logra opacificación adecuada de las arterias pulmonares para estudio de TEP. Arbol traqueobronquial permeable. Las opacidades parenquimatosas previamente descritas no se identifican en este examen. No se observa condensación. Nódulos pulmonares bilaterales de 5 mm o menos que retrospectivamente se confundían con las opacidades pulmonares descritas y que estaban presentes previamente. No han cambiado de tamaño. No se observa derrame pleural. Grandes vasos mediastínicos de diámetro normal. La aorta ascendente mide 31 mm y la descendente 24 mm de diámetro mayor. El tronco de la arteria pulmonar mide 27 mm. No se logra visualizar trombo crónico descrito en examen previo por limitación técnica. Corazón de tamaño normal. Pericardio sin alteraciones. Linfonodos prevascular y pretraqueal superior derecho de tamaño dentro de límites normales. Hernia hiatal por deslizamiento.
IMPRESIÓN: Pequeños nódulos sólidos de naturaleza indeterminada. Hernia hiatal.